Tomografía computada de tórax
Descripción de hallazgos: Examen técnicamente adecuado, con buena opacificación de la arteria pulmonar y sus ramas. No se observan defectos de llene en el árbol arterial pulmonar compatibles con trombos. Tronco de la arteria pulmonar de 29 mm de diámetro. Cámaras cardiacas de tamaño conservado, con relación VD/VI < 1. Algunas placas calcificadas en vasos coronarios. Grandes vasos mediastínicos sin alteraciones. Ateromatosis parcialmente calcificada en aorta y vasos supraaórticos, con estenosis de aproximadamente un 50% en el segmento proximal de la arteria subclavia izquierda. Linfonodos paratraqueal inferior derecho, subaórtico e hiliares derechas de hasta 10 mm. Superficies pleurales y pericardio persisten sin alteraciones. Árbol traqueo-bronquial principal permeable. Persisten los focos de condensación y vidrio esmerilado de predominio periférico y basal, sin cambios significativos. Esqueleto torácico sin lesiones. Secuela de fractura de clavícula derecha.
Impresión diagnóstica: Examen sin evidencias de tromboembolismo pulmonar. Ateromatosis aortacoronaria y de vasos supraaórticos. Resto del estudio sin variaciones significativas.